Descripción de hallazgos:
Vía aérea central permeable. Engrosamiento de las paredes bronquiales en forma difusa. Engrosamiento septal discretamente nodular en todos los lóbulos pulmonares, mayor a derecha. Incontables nódulos sólidos de distribución perilinfática de hasta 10 mm. Pequeño foco de condensación en el segmento anterior del lóbulo superior izquierdo de 20 mm. Masa de partes blandas hiliar derecha que capta el contraste forma homogénea que engloba las estructuras bronquiales y vasculares, sin infiltrarlos ni estenosanrlos, que contacta ampliamente la pleura mediastínica y parietal y que mide aproximadamente 7,9 x 7,6 x 6,9 cm en los ejes cefalocaudal, transverso y anteroposterior. Múltiples adenopatías cervicales bajas y supraclaviculares bilaterales de hasta 16 mm en el eje corto. Adenopatías mediastínicas paratraqueales, prevasculares, su aórticas, paraaórticas y subcarinales, de hasta 20 mm. Adenopatías hiliares bilaterales de hasta 16 mm. Adenopatías mamarias internas bilaterales, la mayor a izquierda de 9 mm. Adenopatías paracardíacas de hasta 9 mm. Adenopatía axilar derecha de 14 mm. Adenopatías en ligamento gastrohepático de hasta 8 mm. Derrame pleural bilateral, moderado a derecha y leve a izquierda. Corazón de tamaño normal. Discreto derrame pericárdico. Grandes vasos mediastínicos de trayecto calibre normales. Disminución de la densidad hepática forma difusa. Bazo de tamaño normal.

Impresión diagnóstica:
Masa de aspecto neoplásico hiliar derecha con signos de linfangitis carcinomatosa y derrame pleural bilateral, asociado a múltiples adenopatías cervicales, mediastínicas, hiliares, mamarias internas, paracardíacas y axilares Esteatosis hepática difusa.